Informe de TC de tórax

Hallazgos:
Árbol traqueo-bronquial principal permeable, con leve engrosamiento peribronquial, difuso. Pulmones adecuadamente insuflados, sin imágenes de condensación ni nódulos sospechosos. Atelectasias subsegmentarias bibasales. No se observa derrame pleural ni pericárdico.. Corazón de tamaño normal. Grandes vasos mediastínicos de trayecto y calibre normales. No se observan linfonodos mediastínicos aumentados de tamaño. Hernia hiatal. Esqueleto torácico sin lesiones.

Impresión:
Leve engrosamiento peribronquial. Hernia hiatal.